Hallazgos: Árbol traqueo-bronquial principal permeable. Leve engrosamiento de paredes bronquiales. Pulmones adecuadamente insuflados, sin imágenes de condensación. Nódulo de 5 mm en el lóbulo inferior derecho (imagen 259). Tenues opacidades nodulares centrolobulillares en las regiones superiores. Superficies pleurales y pericardio sin alteraciones. Corazón de tamaño normal. Grandes vasos mediastínicos de trayecto y calibre normales. El tronco de la arteria pulmonar es de calibre normal y mide 25 mm. No se observan linfonodos mediastínicos aumentados de tamaño. Esqueleto torácico sin lesiones de aspecto agresivo. Múltiples calcificaciones esplácnicas.
Impresión diagnóstica: Signos de bronquiolitis respiratoria. Pequeño nódulo pulmonar inferior derecho inespecífico